TC DE TÓRAX
DESCRIPCIÓN DE HALLAZGOS: Se obtuvo adecuada representación de la aorta torácica con la inyección de contraste endovenoso. La raíz aórtica de morfología tricúspide, con un diámetro aproximado de: Plano valvular: 25 mm Senos de Valsalva: 39 mm Union sinotubular: 30 mm Se confirma una dilatación de la aorta ascendente con un diámetro máximo de 4,6 cm medido a nivel de la bifurcación de la arteria pulmonar. Aorta ascendente no presenta alteraciones parietales. Hay leve ateromatosis calcificada del arco aórtico el cual es de calibre normal (26 mm). La aorta descendente es levemente tortuosa, no presenta alteraciones parietales significativas y tiene un calibre aproximado de 3 cm. Troncos supraaórticos permeables, de morfología convencional y calibre conservado. Arteria pulmonar aumentada de calibre (3,1 cm). Tráquea y bronquios principales permeables. Finas opacidades reticulares corticales en lóbulos inferiores, lóbulo medio y língula asociado a algunas bronquiolectasias por tracción, sin panalización. No observo nódulos ni masas pulmonares. Linfonodos calcificados en la región aortopulmonar.
IMPRESIÓN: Dilatación de la aorta ascendente (diámetro máximo: 4,6 cm). Leve ateromatosis del arco y segmento descendente. Granulomas mediastínicos calcificados, reflejando enfermedad granulomatosa antigua. Alteración pulmonar intersticial sin caracteres de especificidad.